TC DE TÓRAX
HALLAZGOS: Adecuado contraste de la arteria pulmonar. Defectos de llene periféricos y de margen convexo en las ramas para los segmentos basales posterior y lateral del lóbulo inferior derecho, posterior del lóbulo superior izquierdo y basal lateral del lóbulo inferior izquierdo compatibles con trombos, de aspecto crónico. Además hay pérdida de representación de las ramas de la arteria pulmonar para segmentos anterior del lóbulo superior derecho y medial del lóbulo medio y de ramas subsegmentarias prácticamente en todos los lóbulos. No se observa trombos de aspecto agudo. El tronco arterial pulmonar está dilatado, mide 37 mm. Corazón aumentado de tamaño, por dilatación de las cámaras cardíacas derechas. Leve aumento de grosor de la pared del VD, mide 4 mm. Calcificaciones en las arterias coronarias y en el anillo mitral. Dilatación de la vena cava inferior y venas suprahepáticas. Leve cantidad de líquido pericárdico. Aorta torácica de calibre conservado, con calcificaciones parietales. No se observa adenopatías ni derrame pleural. Vía aérea principal permeable. No se observa condensaciones ni nódulos sospechosos. Patrón de atenuación en mosaico pulmonar bilateral. No se observa lesiones óseas infiltrativas.
IMPRESIÓN DIAGNÓSTICA: Tromboembolismo pulmonar crónico bilateral, con signos de hipertensión pulmonar. Ateromatosis aórtica y coronaria.